INFORME DE TC DE TÓRAX

DESCRIPCIÓN DE HALLAZGOS:
Árbol tráqueo-bronquial principal permeable. Leve engrosamiento bronquial difuso. No se obseran imágenes de condensación. Nódulo subpleural de 5mm en el segmento medial del lóbulo medio, con aspecto de linfonodo, sin cambios. No se observan otros nódulos sospechosos. Superficies pleurales y pericardio sin alteraciones. No se observa derrame pleural. Grandes vasos mediastínicos de trayecto y calibre normal. Ateromatosis cálcica aortocoronaria. Corazón de tamaño normal. No se observa linfonodos mediastínicos aumentados de tamaño. No se aprecian lesiones traumáticas ni destructivas en el esqueleto óseo. Cambios degenerativos de la columna dorsal. Duplicación del arco anterior de la quinta costilla derecha.

IMPRESIÓN:
Examen sin evidencia de diseminación torácica de primario conocido. Ateromatosis cálcica aortocoronaria.